Tomografía computada de tórax
ANTECEDENTES CLINICOS: Control Ca de colón et IV en QMT. Se dispone de TC tórax del 30/09/15 para comparar. Árbol traqueo-bronquial principal permeable. Pequeños nódulos pulmonares sin cambios. Impactación mucosa de algunos bronquios subsegmentarios. Corazón de tamaño normal, pericardio fino. Grandes vasos mediastínicos de trayecto y calibre normales. Escasas calcificaciones parietales en arco aórtico y aorta descendente, sin cambios. Linfonodos axilares bilaterales sin cambios de tamaño. No se observan linfonodos mediastínicos aumentados de tamaño. Resto del examen sin cambios.
Impresión: Pequeños nódulos pulmonares estables en tamaño.